Tomografía computada de tórax
ANTECEDENTES CLINICOS: HALLAZGOS: Árbol tráqueo-bronquial principal permeable. Enfisema centrolobulillar y paraseptal de predominio en ambos lóbulos superiores, sin cambios significativos. Pulmones sin imágenes de condensación ni nódulos sospechosos. No se observa derrame pleural. No se observa linfonodos mediastínicos aumentados de tamaño. Corazón de tamaño normal. Grandes vasos mediastínicos de trayecto y calibre normal. Esqueleto torácico sin evidencia de lesiones destructivas.
Impresión: Examen sin evidencia de diseminación intratorácica de su patología de base. Enfisema centrolobulillar y paraseptal de predominio en ambos lóbulos superiores.